Hallazgos:
Se obtuvo adecuada representación de ambas venas yugulares subclavias, tronco venoso y vena cava superior, los que se demuestran permeables. Hay un catéter venoso central ingresando por vía subclavia izquierda con extremo distal a nivel de la vena cava superior. Arteria pulmonar central y sus ramas también se observan permeables. Aorta torácica de calibre normal. Corazón de tamaño conservado. Traquea y bronquios principales permeables. Engrosamiento intersticial caracterizado por opacidades reticulares y engrosamiento peribroncovascular, asociado a pequeños focos de consolidación hacia las bases pulmonares, probablemente reflejando edema. Edema difuso del tejido celular subcutáneo, tejido adiposo mediastínico e intraabdominal asociado a leve derrame pleural bilateral y leve derrame pericárdico.

Impresión diagnóstica:
Sin evidencia de trombosis venosa subclavia. Edema generalizado. Leve derrame pleural bilateral.